TOMOGRAFÍA COMPUTADA DE TÓRAX

HALLAZGOS:
Vía aérea principal permeable. No se observa focos de condensación ni nódulos pulmonares. No se identifica derrame pleural. Grandes vasos mediastínicos permeables y de calibre normal. Corazón de tamaño normal, no se observa derrame pericárdico. Pequeño nódulo calcificado tiroideo izquierdo. No se observa adenopatías hiliares, mediastínicas ni axilares según criterio de tamaño. Prótesis mamaria izquierda. Esqueleto torácico sin lesiones destructivas.

IMPRESIÓN DIAGNÓSTICA:
Sin evidencias de diseminación secundaria.